Hallazgos: Árbol traqueo-bronquial principal permeable. Pulmones disminuidos de volumen. Enfermedad pulmonar difusa de distribución heterogénea, caracterizada por la presencia de panal, bronquiolectasias por tracción y aéreas de retículo, de distribución periférica y predominio basal. Se observa algunas aéreas de vidrio esmerilado en relación a la fibrosis. No se observa focos de condensación ni nódulos pulmonares sospechosos. No se observa derrame pleural ni pericárdico. Corazón aumentado de tamaño, con crecimiento de las cámaras derechas. Ateromatosis coronaria. Tronco de la arteria pulmonar aumentado de calibre, mide 37 mm. Ateromatosis aortica. Vasos supraaórticos de trayectos tortuosos. Linfonodos mediastínicos e hiliares aumentados de tamaño hasta 11 mm de diámetro menor. Lesión tiroidea hipodensa de 5 mm en el lóbulo izquierdo. Cambios degenerativos multisegmentarios de la columna torácica
Impresión: Enfermedad pulmonar difusa fibrosante, con patrón de UIP. Signos de hipertensión pulmonar. Cardiomegalia. Ateromatosis aortocoronaria. Nódulo tiroideo izquierdo. Adenopatías hiliares y mediastínicas.